Informe de TC de tórax
Hallazgos: Cambios postquirúrgicos de recambio valvular con prótesis aórtica metálica. Alambres de esternotomía continuos. Diámetro mayor de la aorta ascendente en el de 34 mm, con arco aórtico torácica de calibre normal. Persiste el flap aórtico residual que se extiende desde la porción proximal del arco aórtico hasta la arteria ilíaca externa izquierda, con similar diámetro aórtico. Lumen falso y verdadero permeables, de similar tamaño. Porción proximal de los troncos supraaórticos se encuentran permeables, sin signos de disección. Origen de vasos coronarios permeables, sin placas obstructivas significativas. Arteria renal izquierda se origina del lumen falso por lo que en el riñón ipsilateral presenta retardo en la captación del medio de contraste, de menor magnitud que en estudio previo. Corazón aumentado de tamaño con dilatación predominantemente de cámaras izquierdas. Menor tamaño de la colección extra pericárdica del mediastino anterior lateral derecho, mide 40 x 60 x 53 mm con un volumen aproximado de 66 cc. Tráquea y bronquios fuentes permeables. Pulmones adecuadamente insuflados. No observo focos de condensación ni nódulos sospechosos. Persisten las bronquiectasias y bandas atelectásicas en el segmento superior del lóbulo inferior izquierdo, sin cambios. No se observa adenopatías hiliares ni mediastínicas. Esqueleto torácico sin lesiones infiltrativas evidentes. Ginecomastia bilateral, mayor a derecha. Hígado de forma y tamaño normal. No observo lesiones focales. Vesícula normalmente distendida, pared fina. Vía biliar de calibre normal Páncreas, bazo, suprarrenales y riñones de tamaño normal. Resto estudio sin cambios significativos.
Impresión diagnóstica: Disección aórtica Stanford A operada, sin cambios respecto estudio previo. Colección líquida mediastínica anterior, de menor volumen. Cardiomegalia.